TOMOGRAFÍA COMPUTADA DE TÓRAX

HALLAZGOS:
Árbol tráqueo-bronquial principal permeable. No se identifican imágenes de condensación ni nódulos pulmonares sospechosos. Leve enfisema centroacinar no confluente, que ha aumentado levemente respecto al estudio previo. Leve derrame pleural bilateral de densidad líquida, con atelectasias subsegmentarias en ambos lóbulos inferiores. Corazón de tamaño normal. Pericardio fino, sin derrame. Grandes vasos mediastínicos permeables y de calibre normal. Placas ateromatosas mixtas aórticas y en vasos supraaórticos, estos últimos elongados. No se observa adenopatías axilares, hiliares ni mediastínicas. Corazón de tamaño normal, sin derrame pericárdico. Esqueleto torácico sin lesiones agresivas evidentes. Imagen hiperdensa en esternón, con densidad mayor de 1150 UH, con el aspecto de un foco de enostosis. Cambios degenerativos en columna dorsal.

IMPRESIÓN:
Leve enfisema pulmonar. Leve derrame pleural bilateral, con atelectasia subsegmentaria bibasales. Ateromatosis aórtica y de vasos supraaórticos.